Tomografía computada de tórax
Antecedentes: Hernia hiatal moderada. Vómitos alimentarios. Obs hernia recidivada versus estrangulada.
Hallazgos: Árbol traqueobronquial principal permeable. No identifico focos de condensación ni nódulos pulmonares sospechosos. Fenómenos hipoventilatorios bibasales. No se observa derrame pleural ni neumotórax. Corazón de tamaño normal. No se identifica derrame pericárdico. Grandes vasos mediastínicos de calibre conservado. Placas de ateroma calcificadas marginales aórticas y arterias coronarias. Linfonodos mediastínicos de tamaño normal. Cambios postquirúrgicos de funduplicatura de Nissen con hernia hiatal por deslizamiento. Cambios degenerativos de la columna dorsal.
Impresión: Cambios postquirúrgicos de funduplicatura de Nissen con hernia hiatal por deslizamiento, sin signos de complicación. Ateromatosis aórtica y de arterias coronarias.